Descripción de hallazgos: Vía aérea principal permeable. Disminución de volumen del pulmón izquierdo, con atelectasia casi completa del lóbulo inferior persistiendo algunas áreas del segmento superior insuflados. El lóbulo superior izquierdo también disminuido de volumen y con opacidades periféricas en vidrio esmerilado de aspecto atelectásico. No se observa focos de condensación. Nódulo sólido de 5 mm en el segmento lateral del LM (imagen 147), inespecífico. Pericardio sin alteraciones. No se observa derrame pleural. Corazón de tamaño aumentado, con mayor dilatación de ambas aurículas. Calcificación valvular aórtica y de vasos coronarios. El tronco de la arteria pulmonar mide 34 mm. Resto de los grandes vasos mediastínicos de trayecto y calibre normales, con severa ateromatosis mixta aórtica, identificando algunas placas irregulares y ulceradas en aorta descendente, aunque marginadas por calcificaciones. Elongación y ateromatosis de vasos supraaórticos. No se observan linfonodos mediastínicos ni axilares aumentados de tamaño. No se identifican lesiones óseas destructivas. Nódulos tiroideos hipodensos bilaterales de hasta 10 mm. Esófago algo dilatado y con contenido líquido aéreo. Hernia diafragmática izquierda con ascenso hacia el tórax del fondo y cuerpo gástricos con rotación mesentero-axial, riñón y glándula suprarrenal izquierdos, bazo, parte del cuerpo y cola del páncreas, asas de intestino delgado y colon, vasos y tejido adiposo mesentéricos. Hígado con imagen de aspecto quístico de 7 mm en el segmento IVa, quiste renales bilaterales de aspecto simple de hasta 42 mm a derecha y divertículos colónicos sin signos de complicación.
Impresión diagnóstica: Gran hernia diafragmática izquierda, con ascenso de órganos abdominales hacia el tórax que determinan significativa disminución de volumen del pulmón izquierdo. Ateromatosis aortocoronaria y de vasos supraaórticos. Cardiomegalia, con dilatación de ambas aurículas. Dilatación del tronco de la arteria pulmonar. Nódulos tiroideos bilaterales. Quistes hepáticos y renales bilaterales, Divertículos colónicos.